TC de tórax
Descripción de hallazgos: Árbol traqueo-bronquial principal permeable. Pulmones adecuadamente insuflados, sin imágenes de condensación. En el segmento basal anterior del LII y en el segmento superior del LID, se identifican tres nódulos sólidos no calcificados, el mayor de ellos de hasta 28 mm. En la língula se identifica una masa sólida de hasta 36 mm, de similares características. Superficies pleurales y pericardio sin alteraciones. Corazón de tamaño normal. Grandes vasos mediastínicos de trayecto y calibre normales. No se observan linfonodos mediastínicos aumentados de tamaño. Esqueleto torácico sin lesiones de aspecto agresivo.
Impresión: Lesiones pulmonares bilaterales compatibles con metástasis.